Informe de TC de tórax
Hallazgos: Árbol tráqueo-bronquial principal permeable. Leve engrosamiento de la pared de la vía aérea principal, con algunas bronquiectasias cilíndricas bibasales. No se observa focos de condensación ni nódulos pulmonares sospechosos. Tenue opacidad en vidrio esmerilado de 5 mm en el segmento apical del lóbulo superior derecho (imagen 104). Enfisema pulmonar leve de predominio paraseptal. Superficies pleurales y pericárdicas sin alteraciones. Corazón de tamaño normal. Grandes vasos mediastínicos de calibre y trayecto conservado. Placas calcificadas coronarias. No se observa linfonodos mediastínicos mayores de 10 mm de diámetro menor. Pequeña hernia hiatal por deslizamiento. Foco de enostosis en el cuerpo vertebral de T4 y en el cuerpo vertebral de T11.
Impresión diagnóstica: Examen sin evidencias de diseminación al tórax de primario conocido. Enfisema pulmonar leve. Bronquiectasias bibasales. Ateromatosis coronaria. Hernia hiatal.